TC de tórax

Descripción de hallazgos:
Árbol traqueo traqueobronquial principal permeable, con algunas secreciones en tráquea y bronquios fuentes. En segmento anterior del lóbulo superior derecho se observan tres opacidades nodulares pulmonares pericisurales de hasta 8mm y de morfología poligonal, que pueden corresponder a linfonodos intrapulmonares. Nódulos calcificados de 5 y hasta 8mm en lóbulo superior e inferior izquierdos, benignos. No se observa focos de condensación. Pleura y pericardio sin alteraciones. Grandes vasos mediastínicos de calibre normal. Como variante anatómica la arteria vertebral izquierda nace del arco aórtico. Algunas placas ateromatosas parcialmente calcificadas en aorta. Pequeña adenopatía paratraqueal inferior derecha de 11 mm, con hilio graso habitual. Esqueleto torácico sin lesiones de aspecto destructivo. Nódulos tiroideos bilaterales, a derecha de hasta 9 mm.

Impresión diagnóstica:
Ateromatosis aórtica. Pequeña adenopatía mediastínica, inespecífica. Nódulos tiroideos.